TC de tórax
Hallazgos: Árbol traqueobronquial principal permeable. Atelectasias subsegmentarias basales izquierdas. Parénquima pulmonar sin imágenes de condensación. No han aparecido nódulos pulmonares sospechosos. Pequeño quiste aéreo en lóbulo superior izquierdo, inespecífico y sin cambios. Superficies pleurales y pericardio sin alteraciones. Corazón de tamaño normal. Grandes vasos mediastínicos de trayecto y calibre normales. Escasas calcificaciones parietales del arco aórtico. Adenopatía paratraqueal inferior derecha de 12 mm, sin cambios significativos de tamaño. No observo otros linfonodos mediastínicos aumentados de tamaño. No se aprecia lesiones óseas traumáticas ni destructivas. Imagen hiperdensa en la pared torácica a nivel del lóbulo superior izquierdo.
Impresión: Adenopatía paratraqueal derecha, estable en tamaño. Ateromatosis aórtica.